TC de tórax

Hallazgos:
Adecuada opacificación de la arteria pulmonar y sus ramas. No se observa defectos de llene sugerentes de trombos. Corazón de tamaño límite normal, con relación VD/VI menor a 1. Leve derrame pericárdico. Grandes vasos mediastínicos de trayecto y calibre normales. Tenue ateromatosis calcificada aórtica. Árbol traqueo-bronquial principal permeable. Engrosamiento bronquial difuso. Foco de condensación del segmento anterior del lóbulo superior derecho, múltiples focos de relleno alveolar y vidrio esmerilado de predominio en los lóbulos inferiores y língula, asociados a nódulos centrolobulillares con patrón árbol en brote. Atelectasias subsegmentarias basales bilaterales. Derrame pleural laminar derecho. No se observa derrame pleural izquierdo ni neumotórax. No se observa linfonodos mediastínicos ni hiliares aumentados de tamaño. Esqueleto torácico sin evidencia de lesión ósea traumática ni destructiva.

Impresión:
Angio TC de tórax sin evidencias de tromboembolismo pulmonar. Compromiso alveolar multifocal, nódulos centrolobulillares y engrosamiento bronquial difuso que pueden estar en contexto de un proceso inflamatorio-infeccioso. Leve derrame pericárdico y pleural derecho laminar.